ANTECEDENTES: Neutropenia febril. Neumonía atípica. Leucemia mieloide aguda en quimioterapia.
DESCRIPCIÓN DE HALLAZGOS: Tráquea y bronquios permeables. No se observan focos de condensación o de vidrio esmerilado. Banda atelectásicas gruesas basales bilaterales. Mínima cantidad de líquido pleural bilateral. Aorta torácica y arteria pulmonar de calibre conservado. Vía venosa con extremo en vena cava superior. Corazón aumentado de tamaño. Linfonodos hiliares y mediastínicos de tamaño normal. Linfonodos cervicales inferiores y axilares normales. Nódulo tiroideo izquierdo de 22 mm. Estructura ósea sin lesiones destructivas o infiltrativas.
IMPRESIÓN: Bandas atelectásicas basales bilaterales. Mínima cantidad de líquido pleural bilateral. Cardiomegalia. Nódulo tiroideo izquierdo.